TOMOGRAFÍA COMPUTADA DE TÓRAX

HALLAZGOS:
Examen técnicamente adecuado, con buena opacificación de la arteria pulmonar y sus ramas. No se observan defectos de llene en el árbol arterial pulmonar compatibles con trombos. Tronco de la arteria pulmonar de 23 mm de diámetro. Cámaras cardiacas de tamaño conservado, con relación VD/VI < 1. Grandes vasos mediastínicos permeables. Ateromatosis aórtica, coronaria, de vasos supraaórticos y de ramas aórticas viscerales visibles en el abdomen. No se observan linfonodos mediastínicos aumentados de tamaño. Superficies pleurales y pericardio sin alteraciones. Árbol traqueo-bronquial principal permeable. Opacidades nodulares centrolobulillares de predominio en lóbulos superiores asociadas a focos de atenuación en vidrio esmerilado, de distribución bilateral, difuso y extenso. Algunos focos de retículo fino, subpleural, en segmentos basales, mayor a derecha. No se observa panalización Finas atelectasias bibasales. Esqueleto torácico sin evidencia de lesiones traumáticas ni destructivas, con cambios degenerativos multisegmentarios e hipercifosis dorsal. Pequeña hernia hiatal, sin signos de complicación. Reservorio de quimioterapia pectoral derecho, conectado a catéter subclavio derecho.

IMPRESIÓN:
Examen sin evidencia de tromboembolismo pulmonar. Extensas opacidades en vidrio esmerilado bilaterales, con mayor probabilidad inflamatorio o relacionado al tratamiento. Ateromatosis aortocoronaria y de ramas viscerales.